TC de tórax

Hallazgos:
Vía aérea principal permeable. Engrosamiento difuso de las paredes bronquiales. No se observa imágenes de condensación ni nódulos sospechosos. Pequeños nódulos de 2 mm en lóbulos superiores derecho (imagen 80 y 102) e izquierdo (imagen 116), inespecíficos, posiblemente correspondan a pequeñas impactaciones mucosas. Pequeña opacidad subpleural alargada de aspecto atelectásico en el segmento superior del lóbulo inferior derecho. Corazón de tamaño normal. Pericardio normal. No se observa derrame pleural. Grandes vasos mediastínicos de calibre y trayecto normales. El tronco arterial pulmonar mide 28 mm. Adenopatías en cadenas mamarias internas, retropectorales y axilares bilaterales (hasta 14 mm). Pequeños linfonodos hiliares bilaterales de hasta 8 mm. Esqueleto torácico sin lesiones infiltrativas ni destructivas. El bazo que mide 14,6 cm en su eje mayor. Pequeñas adenopatías retroperitoneales de hasta 11 mm en el eje menor.

Impresión diagnóstica:
Adenopatías en cadenas mamarias, axilares, retropectorales y retroperitoneales, asociadas a esplenomegalia, que, si bien pueden ser inespecíficas, podrían traducir patología linfoproliferativa.